Descripción de hallazgos: Se obtiene contraste adecuado de la arteria pulmonar y sus ramas. No se observa defectos de llene sugerentes de trombo. Cámaras cardiacas de tamaño normal. Relación VD/VI menor a 1. Árbol tráqueo-bronquial principal permeable. Grandes vasos mediastínicos de trayecto y calibre normal. Pulmones bien insuflados, sin sombras de condensación ni nódulos. No se observa derrame pleural. No se observa linfonodos mediastínicos aumentados de tamaño.
Impresión diagnóstica: Examen sin evidencias de tromboembolismo pulmonar.